DESCRIPCIÓN DE HALLAZGOS:
Examen técnicamente adecuado, con buena opacificación de la arteria pulmonar y sus ramas. Defecto de llene central en la rama de la arteria pulmonar del segmento basal lateral del lóbulo inferior izquierdo, compatible con trombo. Tronco de la arteria pulmonar de 26 mm de diámetro. Cámaras cardiacas de tamaño conservado, con relación VD/VI < 1. Grandes vasos mediastínicos sin alteraciones. No se observan linfonodos mediastínicos aumentados de tamaño. Derrame pleural izquierdo, de leve cuantía. Pericardio sin alteraciones. Árbol traqueo-bronquial principal permeable. Focos de condensación de los segmentos basales de lóbulo inferior izquierdo.

IMPRESIÓN:
Tromboembolismo pulmonar, de aspecto reciente, en la rama del segmento basal lateral del lóbulo inferior izquierdo, sin sobrecarga ventricular asociada. Focos de condensación en el lóbulo inferior izquierdo. La asociación con tromboembolismo de la rama arterial correspondiente sugiere infarto como posible origen. Se sugiere controlar. Derrame pleural izquierdo.